Hallazgos:
Examen técnicamente adecuado, con buena opacificación de la arteria pulmonar y sus ramas. No se observan defectos de llene en el árbol arterial pulmonar compatibles con trombos. Tronco de la arteria pulmonar de 24 mm de diámetro. Cámaras cardiacas de tamaño conservado, con relación VD/VI < 1. Grandes vasos mediastínicos sin alteraciones. No se observan linfonodos mediastínicos aumentados de tamaño. Árbol traqueo-bronquial principal permeable. Tenues opacidades reticulares bibasales posteriores y en vidrio esmerilado, impresionan secundarias a fenómenos hipoventilatorios. Esqueleto torácico sin lesiones. Tiroides aumentada de tamaño de forma difusa.

Impresión:
Examen sin evidencias actuales de tromboembolismo pulmonar. Bocio difuso.